Informe de TC de tórax
Descripción de hallazgos: Tráquea y bronquios principales permeables. Engrosamiento bronquial leve, difuso bilateral. Escaso contenido con densidad de partes blandas en tráquea distal y bronquio fuente izquierdo, posiblemente secreciones. Pulmones sin focos de condensación. Discretas atelectasias subsegmentarias en língula y lóbulos inferiores. En cortes espirativos se han hecho más evidentes áreas parcheadas de atrapamiento aéreo, de predominio en ambos lóbulos inferiores. Pleura y pericardio sin alteraciones. Corazón de tamaño normal. Grandes vasos mediastínicos de calibre y trayecto normal. Como variante anatómica se identifica origen común del tronco braquio cefálico derecho y la arteria carótida común izquierda. Fina ateromatosis aorto coronaria. No se observan linfonodos mediastínicos ni hiliares mayores a 10 mm. Importante aumento de volumen de las partes blandas periarticulares de la articulación acromio clavicular izquierda, con aumento de atenuación del tejido adiposo circundante y algunas erosiones del extremo proximal de la clavícula. No se identifican colecciones circundantes.
Impresión: Engrosamiento bronquial difuso y áreas de atrapamiento aéreo parcheadas bilaterales, compatibles con bronquiolitis. Los hallazgos descritos a nivel acromioclavicular izquierdo sugieren un cuadro inflamatorio-infeccioso de la articulación. Ateromatosis aorto coronaria.